Tomografía computada de tórax
Hallazgos: El examen confirma la presencia de una extensa masa mediastínica anterior y superior, que mide hasta 6,2 x 7,7 cm en sus diámetros antero posterior y transverso, es de aspecto heterogéneo, con calcificaciones gruesas en su espesor y con una extensión inferior paracardiaca derecha, donde existe otra masa necrótica de 61 x 47 mm. Signos de invasión de la vena cava superior, vena innominada y venas pulmonares superiores derechas, lo que determina obstrucción casi total de la vena innominada con circulación colateral de la hemiácigos. Invasión del pericardio y la pleura mediastínica adyacentes a la masa. Adenopatías mediastínicas anteriores de hasta 18 mm. Una de ellas en la región paratraqueal superior derecha invade la vena subclavia. Masas sólidas heterogéneas en relación, la mayor de ellas mide 8,4 x 2,6 cms, ubicadas en el receso costofrénico anterior y posterior de la cavidad pleural, improntando el diafragma. Árbol tráqueo-bronquial principal permeable. Opacidad en vidrio esmerilado y algunos septos interlobulillares engrosados en el lóbulo medio, adyacentes a la masa mediastínica. Atelectasia plana del LID. Corazón de tamaño normal.
Impresión: Masa neoplásica del mediastino anterior y superior, con signos de invasión transvenosa, invasión pericárdica y pleural, adenopatías metastásicas mediastínicas e implantes secundarios pleurales. Considerar una neoplasia tímica invasiva como primera posibilidad.